TC de tórax
Hallazgos: Examen técnicamente adecuado, con buena opacificación de la arteria pulmonar y sus ramas. Defectos de llenado centrales en arterias pulmonares segmentarias para el lóbulo inferior izquierdo, para el lóbulo superior izquierdo y para el lóbulo inferior derecho, compatibles con trombos. Tronco de la arteria pulmonar de 30 mm de diámetro. Cámaras cardiacas de tamaño conservado, con relación VD/VI < 1. Ateromatosis cálcica del cayado aórtico y mixtas de la aorta descendente intratorácica, con una placa ulcerada a nivel de D10, sin compromiso evidente de principales ramas viscerales. No se observan linfonodos mediastínicos aumentados de tamaño. Superficies pleurales y pericardio sin alteraciones. Árbol traqueo-bronquial principal permeable. Pulmones adecuadamente insuflados, sin imágenes de condensación ni nódulos. Esqueleto torácico sin lesiones.
Impresión: Hallazgos compatibles con tromboembolismo pulmonar bilateral segmentario, sin signos tomográficos de sobrecarga ventricular. Ateromatosis mixta de la aorta descendente.